HALLAZGOS: Árbol traqueo-bronquial principal permeable. Pulmones adecuadamente insuflados, sin imágenes de condensación ni nódulos sospechosos. Bandas atelectásicas lineales basales izquierdas. Superficies pleurales y pericardio sin alteraciones. Corazón de tamaño normal. Grandes vasos mediastínicos de trayecto y calibre normales. No se observan linfonodos mediastínicos aumentados de tamaño. Lesión osteolítica con componente de partes blandas en la porción evaluable de la cabeza humeral izquierda.
IMPRESIÓN: Examen sin evidencias de diseminación en el tórax de su primario conocido.